INFORME DE TC DE TÓRAX

HALLAZGOS:
Examen técnicamente adecuado, con buena opacificación de la arteria pulmonar y sus ramas. No se observa defectos de llene sugerentes de trombos. Tronco de la arteria pulmonar de 29 mm de diámetro. Grandes vasos mediastínicos de trayecto conservado. Calcificaciones de los troncos supraaórticos. Superficies pleurales y pericardio sin alteraciones. Cámaras cardiacas de tamaño conservado, con relación VD/VI < 1. No se observa linfonodos mediastínicos aumentados de tamaño. Árbol traqueo-bronquial principal permeable. Atelectasia parcial de los segmentos anterior y posterior del lóbulo superior derecho, asociado a bronquiectasias, de aspecto secuelar. No se observa imágenes de condensación. Nódulo de 8 mm en el segmento lingular (imagen 134). Esqueleto torácico sin lesiones traumáticas ni infiltrativas

IMPRESIÓN:
Sin evidencia de tromboembolismo pulmonar. Atelectasia parcial del lóbulo superior derecho, de aspecto secuelar. Nódulo pulmonar lingular de naturaleza indeterminada.